Tomografía computada de tórax

Hallazgos:
Vía aérea principal permeable. Pulmones sin imágenes de condensación. Nódulo pulmonar sólido de 5 mm en el segmento anterior del lóbulo superior derecho. Nódulos subpleurales bilaterales, algunos de morfología poligonal de hasta 7 mm. No se observa derrame pleural ni neumotórax. Aorta ascendente dilatada a 40 mm. Corazón de tamaño normal. No se observan linfonodos mediastínicos mayores de 10 mm. El plano adiposo subcutáneo de la región supraclavicular izquierda presenta mayor volumen respecto al contralateral, sin identificarse lesión tumoral propiamente tal, numerosos linfonodos supraclaviculares, si bien menores de 10 mm.

Impresión:
Nódulos pulmonares bilaterales de naturaleza indeterminada. Lipomatosis supraclavicular izquierda. Dilatación leve de aorta ascendente.